Tomografía computada de tórax

Hallazgos:
Árbol traqueo-bronquial principal permeable. Engrosamiento bronquial, dilatación bronquial cilíndrica y tapones mucosos en los bronquiolos segmentarios, predominantemente en el lóbulo medio y língula, asociado a atelectasias subsegmentarias y leve condensación. Numerosos nódulos centrolobulillares en el lóbulo superior derecho, língula y lóbulo medio, en gran proporción con morfología de árbol en brote. Nódulo de 3 mm en el segmento apical del LSD (imagen 70). No se observan nódulos de carácter sospechoso. Superficies pleurales y pericardio sin alteraciones. Corazón de tamaño normal. Grandes vasos mediastínicos de trayecto y calibre normales. No se observan adenopatías hiliares o mediastínicas. Esqueleto torácico sin lesiones traumáticas ni destructivas. Hemangioma en cuerpo vertebral L2.

Impresión diagnóstica:
Bronquiectasias, signos inflamatorios bronquiales y bronquiolitis infecciosa en el lóbulo medio, língula y lóbulo superior derecho. Se sugiere considerar en el diagnóstico diferencial una infección por micobacterias atípicas (MAC).